Hallazgos: Vía aérea principal permeable. No se observa focos de condensación. Pequeñas bronquiectasias cilíndricas para los segmentos anteriores de los lóbulos superiores, língula y lóbulo medio. Tenue patrón en mosaico pulmonar bilateral, con opacidades en vidrio esmerilado parcheadas, que no se acentúa significativamente en adquisiciones en espiración. Pequeños nódulos pulmonares bilaterales sin variaciones, el de mayor tamaño se encuentran en segmento apical de lóbulo superior derecho de aproximadamente 3 mm (I:33). No se observa nódulos sospechosos. Superficies pleurales y pericardio sin alteraciones. Corazón de tamaño normal. Grandes vasos mediastínicos de calibre y trayecto normales. El tronco de la arteria pulmonar mide aproximadamente 27 mm. Ateromatosis aorto-coronaria. No se observa adenopatías mediastínicas. Cambios postquirúrgicos en el plano celular subcutáneo y muscular de la pared costal derecha, en relación a resección de lesión de estirpe lipomatosa, sin evidencia de lesión residual ni complicaciones. No se observa lesiones óseas traumáticas ni destructivas en el esqueleto visualizado. Engrosamiento del plano cutáneo de la mama derecha, posiblemente residual postratamiento. Pequeño quiste renal derecho.
Impresión: Bronquiectasias bilaterales. Cambios postquirúrgicos en partes blandas de la pared costal derecha. Ateromatosis aortocoronaria.